Tomografía computada de tórax

Descripción de hallazgos:
Tráquea y grandes bronquios de calibre y trayecto normales. No se demostró nódulos pulmonares sospechosos. Leve dilatación cilíndrica de los bronquios de los lóbulos medios, sin engrosamiento parietal ni otras alteraciones. Corazón de tamaño normal, aorta torácica con calcificación del arco y segmento descendente así como del origen de troncos supraaórticos. Esófago torácico de aspecto conservado. Pequeña hernia hiatal. No observo adenopatías mediastínicas, hiliares ni supraclaviculares. No hay derrame pleural ni pericárdico.

Impresión:
No se demostró evidencia de diseminación neoplásica torácica. Ateromatosis de la aorta torácica.